Descripción de hallazgos: Vía aérea central permeable. Estructuras vasculares mediastínicas de trayecto y calibre normales. No se observa linfonodos mediastínicos aumentados de tamaño. Corazón de tamaño normal. Pericardio fino. No se observan nódulos pulmonares sospechosos. No se observa derrame pleural. Nódulo sólido mamario derecho de 25 mm. No se observan lesiones en el esqueleto visible. Pequeño nódulo tiroideo hipodenso de 3 milímetros de diámetro del lóbulo izquierdo de aspecto quístico
Impresión: Sin evidencia de diseminación intratorácica de su enfermedad de base.